TC DE TÓRAX
DESCRIPCIÓN DE HALLAZGOS: Vía aérea principal permeable. No se observa focos de condensación. Dos nódulos de 4 mm en el segmento basal lateral del lóbulo inferior izquierdo (imágenes 210 y 215). No se observa derrame pleural. Grandes vasos mediastínicos permeables y de calibre normal. Calcificaciones en la raíz aórtica. Corazón de tamaño normal. No se observa derrame pericárdico. Linfonodos cervicales inferiores izquierdos de hasta 17 mm. Linfonodo supraclavicular derecho de 11 mm. No se observa linfonodos mediastínicos mayores de 10 mm. Linfonodos axilares bilaterales de hasta 20 mm a izquierda. Esqueleto torácico sin lesiones destructivas.
IMPRESIÓN: Adenopatías axilares bilaterales y cervicales inferiores izquierdas. Pequeños nódulos pulmonares izquierdos de naturaleza indeterminada. Ateromatosis aórtica.